Informe de TC de tórax
Hallazgos: Vía aérea principal permeable. No se observa imágenes de condensación. No se observa derrame pleural. Grandes vasos mediastínicos de calibre conservado, con algunas placas de ateromas parietales aórticas. Linfonodos mediastínicos de tamaño normal. Linfonodos hiliares bilaterales de hasta 8 mm. Corazón de tamaño normal. Esqueleto torácico sin lesiones.
Impresión: Linfonodos hiliares bilaterales levemente aumentados de tamaño, inespecíficos. Ateromatosis cálcica aórtica.